TC DE TÓRAX

HALLAZGOS:
Árbol tráqueo-bronquial principal permeable. Moderado derrame pleural derecho que ocupa un 40% aprox del hemotórax. Se asocia a condensación y atelectasia en el lóbulo inferior y lóbulo medio. No se observan nódulos sospechosos. Grandes vasos mediastínicos de trayecto y calibre normal. Placas de calcio en la pared aórtica y Linfonodos mediastínicos e hiliares de tamaño normal. Corazón de tamaño normal. Nódulos tiroideso parcialmente delimitados de hasta 11 mm. Signos de daño hepático crónico y colelitiasis.

IMPRESIÓN DIAGNÓSTICA:
Moderado derrame pleural derecho. Condensación y atelectasia del lóbulo inferior derecho y lóbulo medio. Nódulos tiroideos.